TOMOGRAFÍA COMPUTADA DE TÓRAX

DESCRIPCIÓN DE HALLAZGOS:
Cáncer testicular en seguimiento. Se cuenta con exámenes previos, último de septiembre de 2018. Hallazgos. Vía aérea principal permeable. No se observa focos de condensación ni nódulos pulmonares. Tampoco derrame pleural. Grandes vasos mediastínicos permeables y de calibre normal. Corazón de tamaño normal, no se observa derrame pericárdico. No se identificaron adenopatías ni lesiones óseas agresivas.

IMPRESIÓN:
Sin evidencia de diseminación torácica.